TC de tórax

Hallazgos:
Examen técnicamente adecuado, con buena opacificación de la arteria pulmonar y sus ramas. No se observan defectos de llene en el árbol arterial pulmonar compatibles con trombos. Tronco de la arteria pulmonar de 25 mm de diámetro. Cámaras cardiacas de tamaño conservado, con relación VD/VI < 1. Grandes vasos mediastínicos sin alteraciones. No se observan linfonodos mediastínicos aumentados de tamaño. Superficies pleurales y pericardio sin alteraciones. Árbol traqueo-bronquial principal permeable. Pulmones adecuadamente insuflados, sin imágenes de condensación ni nodulos mayores de 3 mm. Bandas atelectásicas basales subsegmentarias. Esqueleto torácico sin lesiones traumáticas ni infiltrativas evidentes. Hernia de Bochdalek izquierda. En imágenes de abdomen superior se observa dilatación de la vía biliar extrahepática de hasta 15 mm y una imagen ovalada parcialmente calcificada con densidades grasas en su interior de 34 mm en la región subhepática derecha que puede corresponder a infarto omental antiguo según antecedentes previos.

Impresión diagnóstica:
Examen sin evidencias de tromboembolismo pulmonar. Bandas atelectásicas basales subsegmentarias. Hernia de Bochdalek izquierda. Dilatación de la vía biliar extrahepática sin un factor obstructivo evidente. Colecistectomizada. Imagen nodular sugerente de infarto omental antiguo.